Tomografía computada de tórax
Hallazgos: Examen técnicamente adecuado, con buena opacificación de la arteria pulmonar y sus ramas. No se observan defectos de llene en el árbol arterial pulmonar compatibles con trombos. Tronco de la arteria pulmonar de 21 mm de diámetro. Cámaras cardiacas de tamaño conservado, con relación VD/VI < 1. Grandes vasos mediastínicos sin alteraciones. No se observan linfonodos mediastínicos aumentados de tamaño. Superficies pleurales y pericardio sin alteraciones. Árbol traqueo-bronquial principal permeable. Pulmones adecuadamente insuflados, sin imágenes de condensación, vidrio esmerilado, ni nódulos sospechosos. Esqueleto torácico sin lesiones traumáticas ni infiltrativas. En los segmentos visibles del abdomen se identifica la vesícula con al menos 3 cálculos calcificados.
Impresión: Examen sin evidencias de tromboembolismo pulmonar. Estudio negativo para neumonía. Colecistolitiasis.